TC DE TÓRAX

HALLAZGOS:
Árbol tráqueo-bronquial principal permeable. En segmento anterior de LSI se observa condensación paracardiaca izquierda, de menor tamaño que examen previo, y que actualmente se representa como una banda con leve dilatación bronquial en su interior. Ya no se observan las otras condensaciones vistas en exámenes previos. Pequeñas líneas atelectásicas en segmento basal posterior y lateral del LII Múltiples pequeños nódulos de pulmón izquierdo, de hasta 3 mm. en región de ubicación de las condensaciones previamente visibles. En la pleura mediastínica superior se observa un engrosamiento de al menos 5 mm y en las regiones paravertebrales lesiones nodulares fusiformes de partes blandas que miden hasta 2.2 cm. No se observa derrame pleural en este control. Grandes vasos mediastínicos de trayecto y calibre normal. Tronco de arteria pulmonar 30 mm. Corazón de tamaño normal. Leve derrame pericárdico. No se observa linfonodos mediastínicos aumentados de tamaño.

IMPRESIÓN DIAGNÓSTICA:
Condensación en LSI de menor tamaño que en examen previo. Numerosos pequeños nódulos en campo pulmonar izquierdo, posiblemente inflamatorios. Lesiones nodulares paravertebrales y engrosamiento pleural apical derecho que no estaba presente en estudio anterior y que pueden representar infiltración leucémica.